TC de tórax
Hallazgos: Vía aérea central permeable. No se identifican imágenes de condensación ni nódulos pulmonares sospechosos. Superficies pleurales y pericardio sin alteraciones. Corazón de tamaño normal. Grandes vasos mediastínicos de calibre y trayecto normal. No se identifican adenopatías mediastínicas ni axilares. Esqueleto torácico sin lesiones agresivas evidentes.
Impresión diagnóstica: Estudio sin evidencia de diseminación de primario conocido.